Tomografía computada de tórax

Hallazgos:
Árbol traqueo-bronquial principal permeable. Parénquima pulmonar sin nódulos ni condensaciones. Sutiles áreas de vidrio esmerilado periféricas de predominio bibasal posterior que no se modifican en los cortes en prono. Opacidades en vidrio esmerilado peribronquial en el LSD. Superficies pleurales y pericardio sin alteraciones. Corazón de tamaño normal. Grandes vasos mediastínicos de trayecto y calibre normales. El tronco de la arteria pulmonar mide 29 mm. La aorta ascendente mide 40 mm y la descendente 29 mm de diámetro respectivamente, con pequeñas placas ateromatosas calcificadas en su pared. No se observan linfonodos mediastínicos aumentados de tamaño. Osteocondrosis de columna dorsal.

Impresión diagnóstica:
Opacidades en vidrio esmerilado peribronquial en el LSD inespecíficas, posiblemente inflamatorio. Signos de enfermedad pulmonar intersticial inicial. Según antecedentes considerar toxicidad medicamentosa en el diagnóstico diferencial. Leve dilatación de aorta ascendente. Aterosclerosis aórtica.